Descripción de hallazgos: Vía aérea central permeable. Leve engrosamiento difuso de las paredes bronquiales. No se observan focos de condensación ni opacidades en vidrio esmerilado. Tampoco se identifican nódulos sospechosos. Mínimo engrosamiento septal liso apical bilateral. Superficies pleurales sin alteraciones. Corazón de tamaño normal. Pericardio fino. Grandes vasos mediastínicos de calibre normal. Origen común de tronco braquiocefálico derecho y en carótida común izquierda como variante. No se observan adenopatías mediastínicas. Tiroides de tamaño normal con pequeño nódulo hipodenso de 4 mm en el lóbulo izquierdo. No se observa lesiones óseas de aspecto agresivo. Nódulo redondeado en el espesor del tejido subcutáneo de la región preesternal parasagital derecha de 8 mm que contacta plano dérmico. Disminución de la densidad hepática. Aerobilia.
Impresión diagnóstica: Sin evidencia neumonía. Esteatosis hepática difusa. Aerobilia. Pequeño nódulo tiroideo izquierdo. Nódulo dermo-hipodérmico preesternal inespecífico.